Tomografía computada de tórax

Descripción de hallazgos:
Vía aérea principal permeable. No se identifican focos de condensación ni nódulos sospechosos. Tenues opacidades centrolobulillares de predominio en lóbulos superiores, consistente con bronquiolitis respiratoria. No se identifica derrame pleural ni neumotórax. Corazón de tamaño normal. No se identifica derrame pericárdico. Grandes vasos mediastínicos de trayecto y calibre normales. Ateromatosis completa de predominio calcificadas en el arco y segmento descendente de la aorta torácica. No se observan linfonodos mediastínicos aumentados de tamaño. No se identifican lesiones óseas traumáticas ni destructivas en el esqueleto torácico.

Impresión:
Ateromatosis aórtica. Signos de bronquiolitis respiratoria.